TC de tórax

Hallazgos:
Vía aérea central permeable. Pulmones poco insuflados, presentando moderado enfisema de distribución preferente centrolobulillar y predominio en lóbulos superiores. Atelectasia pasiva con bronquios permeables de ambos lóbulos inferiores y la región posterior de lóbulos superiores, en relación a moderado derrame pleural bilateral de distribución uniforme, sin evidencia de encapsulamiento. Dilatación severa de la aorta ascendente que alcanza 7 cm con calcificación severa de la pared de todos segmento de aorta torácica y los tres vasos coronarios. Corazón aumentado de tamaño, calcificación leve de la válvula mitral. No observo calcificación valvular aórtica significativa. El tronco de arteria pulmonar mide 30 mm. El pericardio no presenta calcificaciones, y presentan mínimo derrame residual, cambios postquirúrgicos de drenaje en la región subxifoidea. Edema de las partes blandas subcutáneas del tórax y abdomen visibles. Vía venosa yugular derecha con extremo en vena cava superior. Acuñamiento anterior parcial del cuerpo vertebral T10.

Impresión:
Aneurisma de aorta ascendente. Ateromatosis cálcica aórtica y coronaria. Cardiomegalia. Moderado derrame pleural bilateral asociado a atelectasia pasiva pulmonar. Moderado enfisema pulmonar. Leve derrame pericárdico residual.